Descripción de hallazgos: Válvula aórtica tricúspide, con leve calcificación de uno de sus velos. Las medidas de la aorta son los siguientes: Segmento Medida (mm) Anillo valvular aórtico 24 x 19 Porción sinusal 27 x 27 x 26 Unión sino-tubular 23 x 24 Aorta ascendente proximal 29 x 30 Aorta ascendente distal 34 x 33 Arco aórtico transverso 26 x 26 Arco aórtico distal 22 x 22 Istmo 22 x 23 Extensa ateromatosis parcialmente calcificada aórtica, de vasos supraaórticos y del origen de ramas viscerales abdominales, sin áreas de estenosis significativa. Mayor compromiso está en el arco distal en la aorta descendente torácica. La raíz aórtica presenta placas predominantemente calcificadas y la aorta ascendente tubular presenta escasas placas predominantemente calcificadas. En la aorta torácica descendente, aproximadamente a nivel de T7, se identifica una dilatación de 29 x 22 mm, con placa hipodensa asociada a la presencia de una úlcera penetrante de 9 x 7 mm de profundidad. En el segmento proximal de la arteria subclavia izquierda se observa dos placas parcialmente calcificadas que determinan una estenosis focal menor al 50% de diámetro. En los segmentos visibles de la aorta abdominal se identifica una dilatación aneurismática de la aorta infrarrenal, parcialmente caracterizable, de hasta 28 mm de diámetro, sin signos de complicación. El origen de las arterias coronarias es normal, presentan marcada ateromatosis calcificada Tronco de la arteria pulmonar de 23 mm de diámetro, sin trombos en sus ramas principales. Corazón de tamaño levemente aumentado, por dilatación de la aurícula izquierda. Linfonodos mediastínicos de tamaño normal. Pequeña hernia hiatal por deslizamiento. Superficies pleurales y pericardio sin derrame, pequeñas placas pleurales calcificadas en los segmentos basales posterior y lateral del lóbulo inferior izquierdo. Vía aérea principal permeable. No se identifica imágenes de condensación ni nódulos pulmonares mayores de 5 mm. Quiste renal izquierdo leve 28 mm, exofítico, con pared delgada que realza tras la administración de medio de contraste. Colelitiasis.
Impresión: Extensa ateromatosis aórtica, según lo descrito, con úlcera penetrante en la aorta descendente proximal. Ateromatosis de ramas supraaórtica y coronarias. Dilatación aneurismática de la aorta infrarrenal. Leve dilatación auricular izquierda. Hernia hiatal por deslizamiento. Colelitiasis. Quiste renal izquierdo Bosniak 3.